TOMOGRAFÍA COMPUTADA DE TÓRAX

HALLAZGOS:
Árbol tráqueo-bronquial principal permeable. Bronquiectasias cilíndricas y varicosas aisladas bilaterales. Grandes vasos mediastínicos de trayecto y calibre normal. Tenue opacidad en vidrio esmerilado en ambos pulmonares. Numerosas formaciones quísticas bilaterales de paredes finas, de distintos tamaños, los mayores de hasta 55 mm. Nódulos pulmonares bilaterales de bordes irregulares, dos de ellos adosados a las formaciones quísticas. Presentan gruesas calcificaciones en su espesor. No se observa derrame pleural. No se observa linfonodos mediastínicos aumentados de tamaño. Corazón de tamaño normal. Catéter de quimioterapia con su extremo distal en vena cava superior.

IMPRESIÓN:
La asociación de enfermedad de la vía aérea, vidrio esmerilado, enfermedad pulmonar quística y nódulos calcificados es altamente sugerente de Amiloidosis y Neumonia linfocitica intersticial en el contexto de Síndrome de Sjogren, Sin embargo los nódulos pulmonares calcificados también pueden ser manifestación de localización secundaria de AdenoCa mucinoso.